Informe de TC de tórax
Hallazgos: Árbol traqueo-bronquial principal permeable. No se identifican imágenes de condensación. Cisura accesoria para el segmento basal medial paral el LID. Atelectasia subsegmentaria de la lingula. Nódulos pulmonares bilaterales de hasta 3 mm sin cambios. No se observa derrame pleural. Pericardio sin alteraciones. Corazón de tamaño normal. Grandes vasos mediastínicos de calibre y trayecto normales. No se observan linfonodos mediastínicos aumentados de tamaño. Nódulo hipodenso tiroideo izquierdo de 7 mm. Reservorio de quimioterapia en el tejido subcutáneo de la región infraclavicular derecha con catéter cuyo extremo distal se ubica en vena cava superior. Esqueleto torácico sin lesiones de carácter traumático ni destructivo.
Impresión: Pequeños nódulos pulmonares bilaterales estables.